Hallazgos: Árbol tráqueo-bronquial principal permeable. Grandes vasos mediastínicos de trayecto y calibre normal. Placas calcificadas en las paredes aorticas. Insuflacion pulmonar adecuada. Escaso enfisema centrolobulillar y paraseptal. Pequeño nódulo subpleural de 3 mm de diámetro en el lobulo superior derecho. Fina imagen lineal de aspecto cicatricial en el segmento basal posterior del lobulo inferior izquierdo. No se observa derrame pleural. No se observa linfonodos mediastínicos aumentados de tamaño. Aumento de tamaño de las aurículas. Calcificaciones en arterias coronarias. Imagen quistica pericárdica entre la pared inferior del ventrículo derecho y el diafragma, de aproximadamente 10 x 3 x 4 cm. Disminución del diámetro antero posterior del tórax por pectus excavatum.
Impresión: Enfisema pulmonar leve. Pequeño nódulo pulmonar subpleural de naturaleza indeterminada. Ateromatosis calcica aorto coronaria. Quiste pericárdico. Pectus excavatum.